Descripción de hallazgos: Árbol traqueo-bronquial principal permeable. Pequeño nódulo de 2 mm en el lóbulo medio (imagen 130), inespecífico. No se observa nódulos sospechosos. Pulmones sin imágenes de condensación. Superficies pleurales y pericardio sin alteraciones. Corazón de tamaño normal. Grandes vasos mediastínicos de calibre normal. Como variante anatómica se observa lóbulo de la vena ácigos. No se observa linfonodos mediastínicos aumentados de tamaño. Esqueleto torácico sin lesiones destructivas.
Impresión diagnóstica: Sin hallazgos de significado patológico.